INFORME DE TC DE TÓRAX
HALLAZGOS: Traquea y bronquios permeables, de calibre conservado. Parénquima pulmonar de estructura normal, sin focos de condensación ni nódulos. Pequeños granulomas calcificados bilaterales. No se observa derrame pleural. Grandes vasos de trayecto y calibre conservado. Corazón de tamaño normal. Pericardio sin alteraciones. Linfonodos hiliares y mediastínicos de tamaño normal. Esófago de morfología conservada, con leve distensión en la región proximal, sin evidentes engrosamientos parietales. Colelitiasis como hallazgo incidental. Quiste renal izquierdo.
IMPRESIÓN DIAGNÓSTICA: Examen sin hallazgos sugerentes de neoplásica esofágica. Colelitiasis.